TC de tórax

Descripción de hallazgos:
Se obtiene adecuado contraste de la arteria pulmonar y sus ramas, la cual presenta un diámetro de 20 mm, previo a su bifurcación. En la rama segmentaria común basal y posterior del lobulo inferior derecho se observa un pequeño defecto de llene periférico sospechoso de trombo. Corazón aumentado de tamaño en forma difusa. Se observa opacificación retrógrada de la vena cava inferior, venas suprahepáticas y vena renal derecha. No se observan adenopatías mediastínicas. Aorta torácica de trayecto y calibre habitual. Árbol traqueo bronquial principal con secreciones en su pared posterior, sin engrosamientos focales de su pared. En el segmento superior del lóbulo inferior derecho se observa pequeño nódulo de 4 mm. En el segmento anterior del lóbulo superior se observa imagen quística de 10 mm.

Impresión diagnóstica:
Imagen sospechosa de trombo en rama segmentaria del lobulo inferior derecho Cardiomegalia, con signos de insuficiencia cardíaca derecha. Pequeño nódulo de 4 mm en el segmento superior del lóbulo inferior derecho.